TC de tórax

Descripción de hallazgos:
Tráquea y bronquios principales permeables. Tubo traqueal con extremo distal sobre la carina, en situación baja. No se identifican imágenes de condensación ni nódulos sospechosos. Bandas atelectásicas subsegmentarias de ambos lóbulos inferiores. Mínima retículo subpleural de ambos lóbulos inferiores en áreas declives asociado a pequeñas y escasas bronquiolectasias. Corazón de tamaño normal. Pericardio sin alteraciones. Derrame pleural laminar derecho. Grandes vasos mediastínicos trayecto de calibre conservado. No se identifican linfonodos mediastínicos aumentado de tamaño. Esqueleto torácico sin lesiones óseas de aspecto agresivo. Catéteres venosos centrales derecho e izquierdo con extremos distales insinuado en unión cavo atrial.

Impresión:
Tubo traqueal en situación baja. Derrame pleural laminar derecho. Mínimo retículo subpleural en lóbulos inferiores asociado a pequeñas y escasas bronquiolectasias, inespecíficas.